Tomografía computada de tórax

Descripción de hallazgos:
Cánula de traqueostomía bien posicionada. Sonda enteral avanzada hacia abdomen. Árbol tráqueo-bronquial principal permeable. Traquea de calibre coronal comparativamente disminuido (en vaina de sable). Se identifican múltiples opacidades en vidrio esmerilado en ambas bases pulmonares, algunas de base pleural, la mayor de ellas de 16 mm. en el segmento basal posterior del LID. Grandes vasos mediastínicos de trayecto y calibre normal, con placas calcicas parietales en Aorta y vasos supra aórticos Pulmones bien insuflados. Bandas atelectásicas bibasales y en segmento anterior del LSD. No se observa derrame pleural. Linfonodos mediastínicos menores a 10 mm. de diámetro menor.. Corazón aumentado tamaño, con calcificaciones en arterias coronarias.

Impresión diagnóstica:
Opacidades en vidrio esmerilado bibasales, que pudiesen estar en el contexto de patología inflamatoria- infecciosa.